Tomografía computada de tórax

Hallazgos:
Baja de peso en estudio. Hallazgos. Tráquea y bronquios principales permeables. Estructuras vasculares mediastínicas de trayecto y calibre normales. Leve ateromatosis cálcica aórtica. Corazón de tamaño normal. Pericardio fino. No se observa linfonodos mediastínicos aumentados de tamaño. Discreta dilatación del esófago. No se observan nódulos pulmonares sospechosos. Densidades reticulares periféricas bilaterales, con escasos elementos de fibrosis, predominando en la base pulmonar derecha. La extensión del compromiso se estima visualmente en menos del 10% del volumen pulmonar total.

Impresión diagnóstica:
Enfermedad pulmonar difusa con escasos elementos de fibrosis, patrón indeterminado. Ateromatosis aórtica.